TOMOGRAFÍA COMPUTADA DE TÓRAX
HALLAZGOS: Árbol traqueo-bronquial principal permeable. Leve enfisema paraseptal apical bilateral, similar a estudio previo. Cambios post-quirúrgicos, suturas metálicas en lóbulo superior derecho y suturas en segmento basal lateral del lóbulo inferior derecha. No se observa imágenes de condensación. Nódulo de 6 mm en superficie mediastínica del lóbulo superior derecho (imagen 137), sin cambios; nódulo en segmento posterior del lóbulo superior derecho que mide 7 mm que aumentó de tamaño (imagen 111, previo 4 mm); nódulos de 5 (imagen 193), y nódulo de 6 mm (imagen 211), que se encuentran en lóbulo medio y segmento basal lateral del lóbulo inferior derecho respectivamente, éstos dos últimos no se encontraban en examen anterior. Superficies pleurales y pericardio sin alteraciones. Área de adelgazamiento focal del septo interventricular, con leve abombamiento hacia el VD. Grandes vasos mediastínicos de trayecto y calibre normales. Arco aórtico con algunas calcificaciones marginales. Calcificaciones de la coronaria descendente anterior y stent a este nivel. No se observa linfonodos mediastínicos aumentados de tamaño. Esqueleto torácico sin lesiones destructivas. Signos degenerativos de columna vertebral. Reservorio de quimioterapia pectoral anterior derecho, con extremo de catéter en vena cava superior. Cambios de cirugía de revascularización miocárdica. Electrodos epipericárdicos. Alambres de esternotomía continuos.
IMPRESIÓN: Nódulo pulmonar del lóbulo superior derecho, de mayor tamaño que en examen previo y dos nódulos en lóbulo medio e inferior derecho, de reciente aparición. Resto sin cambios significativos.